Hallazgos: Gran masa tiroidea de aspecto heterogéneo, de límites imprecisos y centro hipodenso, con extensión al mediastino anterior y que ha aumentado significativamente de tamaño con respecto al estudio previo. A modo de ejemplo el lóbulo tiroideo derecho mide 59 x 50 mm en sus diámetros anteroposterior y transverso. Asocia la presencia de adenopatías adyacentes que muestran similares características respecto a la lesión tiroidea, de localización cervical baja y una para traqueal superior derecha de mayor tamaño que mide 29 mm. Esta lesión así como las adenopatías comprimen parcialmente y desplazan estructuras vasculares como la vena subclavia derecha y ambas yugulares y determinan leve a moderada disminución de calibre del la tráquea proximal. Tráquea distal y bronquios permeables. No se observa focos de condensación. Bandas atelectásicas bibasales. Se han hecho evidentes y han aumentado de tamaño otros pequeños nódulos pulmonares bilaterales. A modo de ejemplo, los nódulos del LSD que medían 2 mm (imágenes 53 y 79) ahora miden 6 mm, un nódulo subpleural de 6 mm (imagen 107), ahora mide 9 mm. En el lóbulo superior izquierdo un nódulo subpleural de 3 mm (imagen 80) ahora mide 5 mm. Resolución del derrame pleural bilateral. Pericardio sin alteraciones. Corazón de tamaño normal. Aorta torácica de calibre normal en todos sus segmentos. Presenta placas ateromatosas calcificadas. Troncos supraaórticos permeables. No se identifican otras adenopatías mediastínicas. Esqueleto torácico sin lesiones destructivas evidentes.
Impresión diagnóstica: Aumento de tamaño de los nódulos pulmonares bilaterales, que pueden corresponder a implantes secundarios. Masa tiroidea de aspecto neoplásico asociada a adenopatías adyacentes, que ha aumentado significativamente de tamaño. Ateromatosis aórtica. Resolución del derrame pleural bilateral. Resto del estudio sin cambios.